Hallazgos: Impronta de la pared posterior de la tráquea a nivel del arco aórtico por imagen nodular sin cambios. Similar tamaño de la masa pulmonar derecha que obstruye el bronquio lobar del LSD y LM, con atelectasia secundaria de estos. Atelectasia subsegmentaria del segmento basal anteromedial del LII. Adyacente a esta, se identifican algunos focos de relleno alveolar en segmento basal lateral. Ha aparecido un nódulo de 6 mm en el segmento superior del LII rodeado de una área de vidrio esmerilado, inespecífico. El resto de los nódulos pulmonares múltiples de similar número y tamaño. El engrosamiento pleural derecho no presenta cambios significativos. Corazón de tamaño conservado.Leve derrame pericárdico de similar cuantía. Grandes vasos mediastínicos de trayecto y calibre normales. Adenopatías axilares y mediastínicas conocidas de tamaño estable, a modo ejemplo la adenopatía prevertebral levemente lateralizada a derecha, de mayor tamaño, mide 14 mm (antes 13 mm) en su eje menor. Masa subcarinal de 33 x 25 mm, impresiona invasión por contigüidad de la lesión descrita en el hilio derecho de similar tamaño. Han aparecido múltiples lesiones osteoblásticas redondeadas en el esternón, costales y en el aspecto inferior de T6, compatibles con implantes secundarios.
Impresión diagnóstica: Aparición de lesiones óseas compatibles con metástasis. Estabilidad de la masa pulmonar derecha y las adenopatías mediastínicas Metástasis pulmonares y de la pleura derecha sin cambios significativos. Atelectasia del segmento basal anteromedial izquierdo.